Hallazgos:
Árbol tráqueo-bronquial principal permeable. El nódulo descrito en el bronquio fuente derecho no se visualiza en este estudio. Cambios post quirúrgicos de lobectomía superior izquierda. Persisten bandas de aspecto cicatricial en ambas bases pulmonares, sin cambios con respecto a estudio previo. No se observan focos de condensación ni nódulos pulmonares sospechosos. Pequeños nódulos pulmonares en el lóbulo inferior derecho el mayor de 4 mm (imagen 184), sin cambios con respecto a estudio previo. Persisten las tenues opacidades centrolobulillares descritas en las regiones superiores, sin cambios. Superficie pleural sin alteraciones. Corazón de tamaño normal. Mínima cantidad de líquido pericárdico, sin cambios. Grandes vasos mediastínicos de calibre y trayecto normales. No se observan linfonodos mediastínicos aumentados de tamaño. Clips quirúrgicos en región hiliar izquierda. Persiste aumento difuso del tamaño de la glándula tiroidea, sin cambios. Esqueleto torácico sin lesiones traumáticas ni infiltrativas evidentes.

Impresión:
En este estudio no se visualiza nódulo en bronquio fuente derecho descrito en examen previo y correspondía a secreciones. Resto del examen sin cambios significativos.